TOMOGRAFÍA COMPUTADA DE TÓRAX
HALLAZGOS: Arbol tráqueobronquial principal permeable. Opacidades en vidrio esmerilado de ubicación peribroncovascular, asociado a leve engrosamiento bronquial y escasos nódulillos centrolobulillares agrupados en segmento posterior y lateral de lóbulo inferior derecho y segmento posterior del lóbulo inferior izquierdo, lo que sugiere patología inflamatoria. Superficies pleurales y pericardio sin alteraciones. Corazón de tamaño normal. Grandes vasos mediastínicos de trayecto y calibre normal. No se observan linfonodos mediastínicos mayores a 10 mm. No se observan lesiones óseas traumáticas o destructivas evidentes.
IMPRESIÓN: Focos de bronquiolitis en ambos lóbulos inferiores mayor a derecha.